TC DE TÓRAX

HALLAZGOS:
La opacidad nodular visible del lóbulo medio representa cambios. Los pequeños nódulos pulmonares no mayores de 2 mm, también sin variaciones. No han aparecido otros nódulos. No se observan focos de condensación ni signos de enfermedad intersticial. Grandes vasos de configuración y calibre normal. Corazón de tamaño normal. Linfonodos hiliares y mediastínicos sin alteraciones.

IMPRESIÓN:
Control de pequeños nódulos pulmonares, sin variaciones al comparar con estudio previo.